TC de tórax

Descripción de hallazgos:
Aorta torácica de calibre y trayecto conservados en todos sus segmentos. Tronco de la arteria pulmonar de 26 mm de diámetro. Corazón de tamaño conservado. Derrame pericárdico moderado. Mínimo derrame pleural bilateral, con componente intracisural, sin signos de loculación. Múltiples adenopatías parcialmente calcificadas paratraqueales bilaterales inferiores, subaórticos, hiliares bilaterales y conglomerados subcarinales y paraesofágicos de hasta 26 mm de diámetro. Árbol traqueo-bronquial principal permeable. Nódulos de distribución centrolobulillar, bilaterales difusos. Pequeño nódulo sólido de 6 mm en segmento lateral del lóbulo medio (imagen 158). Atelectasia pasiva basal posterior izquierda. Condensación atelectásica basal posterior derecha. Esqueleto torácico sin lesiones.

Impresión:
Nódulos centrolobulillares bilaterales difusos y adenopatías mediastínicas parcialmente calcificada, de probable etiología infecciosa-inflamatoria. Condensación atelectásica basal posterior derecha. Nódulo pulmonar derecho indeterminado. Derrame pericárdico moderado. Derrame pleural bilateral mínimo.